TC de tórax

Hallazgos:
Se logra adecuado contraste a nivel de arteria pulmonar y sus ramas segmentarias. Defecto de llene endoluminal en arteria del segmento superior del lóbulo inferior derecho, compatible con trombo. Arteria pulmonar de calibre normal, mide hasta 22 mm de diámetro máximo. La relación ventrículo derecho - ventrículo izquierdo es menor a 1 y no se observa desviación del tabique interventricular hacia la izquierda. Aorta toráxica, troncos arteriales supra aorticos y arteria pulmonar de calibre normales y permeables. Corazón de tamaño normal, sin derrame pericardico. Tubo endotraqueal bien situado. Árbol tráqueo-bronquial principal de calibre normal y permeable. Múltiples áreas de patrón micronodular de predominio perilobulillar y cisural asociado a árbol en brote y focos de condensación en segmentos anteriores bilateral. Derrame pleural bibasal. Engrosamiento difuso del tercio distal esofágico con dilatación proximal, asociado a linfonodos carinales y periaorticos mayores a 10 mm.

Impresión diagnóstica:
Signos de tromboembolismo pulmonar en los segmentos descritos. Hallazgos compatibles con ca esófago distal, asociado a linfangitis carcinomatosa, adenopatias mediastínicas y áreas de condensación. Derrame pleural bilateral.